Hallazgos: Árbol tráqueo-bronquial principal permeable. No se observa focos de condensación. Nódulo pulmonar sólido en el segmento posterior del lóbulo superior derecho, de 9 mm (imagen 112), con algunas lobulaciones en este estudio. El nódulo descrito en el segmento superior del lóbulo inferior derecho actualmente no es visible en este estudio. No se identifica la aparición de nuevos nódulos. No se observa derrame pleural. Corazón de tamaño normal. Pericardio sin alteraciones. Grandes vasos mediastínicos de calibre y trayecto normales. Mínima ateromatosis aórtica. No se observa linfonodos mediastínicos aumentados de tamaño. Esqueleto torácico sin lesiones óseas traumáticas ni destructivas evidentes. Reservorio de quimioterapia en la región pectoral izquierda, con catéter venoso central subclavio, cuyo extremo distal se ubica en vena cava superior. Pequeño nódulo tiroideo derecho, sin cambios, actualmente mide 4 mm.
Impresión: Nódulo pulmonar superior derecho de similar tamaño que en estudio anterior. Resolución de un nódulo del LID. Ateromatosis aórtica. Nódulo tiroideo derecho sin cambios significativos.